Tomografía computada de tórax

Descripción de hallazgos:
Tráquea y vía aérea principal permeable. Derrame pleural bilateral, mayor a izquierda asociado a bandas atelectásicas bibasales y atelectasia lingular inferior. Bronquiectasias bilaterales de predominio en segmentos superiores. Tronco de la arteria pulmonar discretamente aumentada de calibre de hasta 3.6 cm. Aorta torácica de calibre normal, con calcificaciones parietales. No se observa linfonodos mediastínicos aumentados de tamaño. Ascitis en cortes abdominales bajos. Signos de gastrectomía con suturas metalicas. Pequeño nódulo de 13 mm que impresiona corresponder a pequeño bazo accesorio. Quiste renal izquierdo de 48 mm, de aspecto simple.

Impresión:
Derrame pleural bilateral extenso a izquierda, laminar a derecha, con atelectasia pasiva del lóbulo inferio izquierdo y de la lingula. Ascitis. Algunas bronquiectasias derechas en lóbulo inferior.